TC de tórax

Hallazgos:
Se obtuvo representación adecuada del territorio arterial pulmonar mediante la inyección de contraste endovenoso. Se demuestra un aumento de calibre del tronco de la arteria pulmonar hasta 32 mm, el cual se observa permeable, al igual que las ramas intrapulmonares hasta el nivel subsegmentario, sin evidenciarse tromboembolismo. En parénquima pulmonar hay tenues áreas de opacidad “vidrio esmerilado” de distribución centro lobulillar con un predominio de los lóbulos superiores, no hay significativo engrosamientos de septos interlobulillares. Derrame pleural bilateral de moderada cuantía a derecha y leve cuantía a izquierda sin demostrarse realce de las hojas pleurales. No hay evidencias de dilatación patológica de las arterias bronquiales. Corazón se ve aumentado de tamaño debido a una dilatación de la aurícula y ventrículo derecho, de modo que la relación de diámetro VD - VI es mayor a 1. Existe incurvación paradojal del septo interventricular e interauricular. Derrame pericárdico de leve cuantía. Extenso reflujo de medio de contraste hacia venas hepáticas.

Impresión diagnóstica:
Signos de hipertensión pulmonar severa sobrecarga de cavidades derecha. No se demostró tromboembolismo pulmonar. Derrame pleural bilateral. Derrame pericárdico.